Tomografía computada de tórax
Descripción de hallazgos: Árbol traqueo-bronquial principal permeable. No se observan imágenes de condensación. Pequeñas opacidades atelectásicas en ambas bases pulmonares. Nódulos pulmonares de 3 y 4 mm en lóbulo superior derecho y lóbulo medio respectivamente (imágenes 211 y 234) Derrame pleural bilateral leve. Corazón de tamaño normal. No se identifica derrame pericárdico. Trombosis de aspecto reciente de la vena yugular interna y braquiocefálica izquierdas, asociado a edema de la región axilar ipsilateral. Catéter de quimioterapia con extremo distal en vena braquiocefálica izquierda, trombosada. El resto los grandes vasos mediastínicos mantiene trayecto y calibre conservados. Leve ateromatosis del arco aórtico. No se observan linfonodos mediastínicos mayores de 10 mm. Esqueleto torácico sin lesiones traumáticas ni infiltrativas.
Impresión diagnóstica: Trombosis de aspecto reciente de las venas yugular interna y braquiocefálica izquierdas, asociado a edema ipsilateral. Pequeñas opacidades atelectásicas bibasales. Nódulos pulmonares derechos, de naturaleza indeterminada. Leve derrame pleural bilateral. Ateromatosis aórtica leve.